Hallazgos: Examen muy limitado por artefacto de movimiento respiratorio y estudio en expiración. Tráquea y bronquios fuentes permeables. Pequeño foco de relleno alveolar en el segmento anterior del lóbulo superior derecho. Cuatro nódulos pulmonares derechos de hasta 5 mm. Focos de enfisema en la periferia de los lóbulos inferiores. No se observa derrame pleural ni neumotórax. Grandes vasos mediastínicos de calibre conservado, con placas de ateromas parietales calcificadas aórticas. Corazón de tamaño conservado. Linfonodos mediastínicos de tamaño normal. Linfonodos supraclaviculares izquierdos de hasta 10 mm. Sonda enteral con extremo infradiafragmático.
Impresión: Pequeño foco de relleno alveolar en el lóbulo superior derecho. Nódulos pulmonares derechos de naturaleza indeterminada. Ateromatosis cálcica aórtica.